TC DE TÓRAX
HALLAZGOS: Tráquea y bronquios principales permeables. Bronquiectasias cilíndricas en ambos lóbulos inferiores de predominio a derecha y en lóbulo medio. Algunas bronquioloectasias por tracción basales derechas y en segmento superior del lóbulo inferior derecho, asociadas a escaso retículo. No se observan imágenes de condensación. Nódulos pulmonares sólidos de 6 y 3 mm en el segmento basal lateral del lóbulo inferior izquierdo (imágenes 202 y 197 respectivamente). No se observan otros nódulos mayores 3 mm. Nódulo pericisural y de morfología triangular en lóbulo medio de 3 mm , con el aspecto de un linfonodo intrapulmonar (imagen 140) Pericardio sin alteraciones. No se observa derrame pleural. Grandes vasos mediastínicos de calibre y trayecto conservado. Corazón de tamaño normal. Calcificaciones en vasos coronarios. No se identifican linfonodos mediastínicos mayores de 10 mm. Esqueleto torácico sin lesiones de aspecto infiltrativo ni destructivas evidentes.
IMPRESIÓN: Pequeños nódulos pulmonares derechos, indeterminados. Bronquiectasias cilíndricas. Ateromatosis coronaria.